HALLAZGOS:
Árbol traqueo-bronquial principal permeable. Bronquiectasias cilíndricas centrales en lóbulos superiores, lóbulo medio, língula y, en menor grado, en los lóbulos inferiores. No se observa focos de condensación ni signos de enfermedad pulmonar intersticial. Engrosamiento focal de la pleura apical bilateral simétrico asociado a algunos fenómenos de retracción del parénquima adyacente, inespecífico. No se observa nódulos pulmonares sospechosos. Nódulo poligonal cisural derecho con aspecto de linfonodo intrapulmonar. Nódulo calcificado de 2 mm en lóbulo inferior izquierdo, benigno. Superficies pleurales y pericardio sin alteraciones. Corazón de tamaño normal. Grandes vasos mediastínicos de trayecto y calibre normales. Placas cálcicas en arterias coronarias y aorta. No se observa linfonodos mediastínicos aumentados de tamaño. Linfonodo calcificado hiliar izquierdo de 6 mm. Esqueleto torácico sin lesiones traumáticas ni infiltrativas evidentes.

IMPRESIÓN:
Bronquiectasias bilaterales. Ateromatosis aortocoronaria.